Informe de TC de tórax

Descripción de hallazgos:
Hipoinsuflación pulmonar. Tráquea y bronquios principales permeables. Gran hernia hiatal con ascenso del fondo gástrico y parte de colon transverso. Atelectasia compresiva del parénquima pulmonar del lóbulo inferior izquierdo adyacente. No se observan nódulos pulmonares sospechosos. Aorta y arteria pulmonar de trayecto y calibre normales. Vena cava izquierda persistente. Escasas placas calcificadas en las paredes aórticas. No se observa linfonodos mediastínicos aumentados de tamaño.

Impresión:
Sin evidencia de lesión neoplásica. Hernia hiatal gigante, con atelectasia compresiva del parénquima pulmonar del lóbulo inferior izquierdo.